HALLAZGOS: Tráquea y bronquios principales permeables. Parénquima pulmonar adecuadamente insuflado, sin imagen de condensación ni opacidad en vidrio esmerilado. Corazón y vasos mediastínicos de calibre y configuración normales, no observo adenopatías mediastínicas. Superficies pleurales, pericardio sin alteraciones. Trazas de enfisema. La imagen de abdomen superior muestra esteatosis hepática.
IMPRESIÓN: Examen negativo para neumonía actual. Esteatosis hepática.